Hallazgos: Se obtiene contraste adecuado de la arteria pulmonar y sus ramas. El tronco de la arteria pulmonar se observa de calibre normal. No se observa defectos de llene sugerentes de trombo hasta ramas segmentarias. Cámaras cardiacas de tamaño normal. Relación ventrículo derecho-ventrículo izquierdo menor a uno. No se observa focos de condensación. Pequeños nódulos pulmonares menores de 5 mm de diámetro adosados a los planos cisurales, posiblemente linfonodos intrapulmonares.